Tomografía computada de tórax

Hallazgos:
Árbol tráqueo-bronquial principal permeable. Masa central de 3 cm en el segmento posterior del lòbulo superior derecho asociada a atelectasia subsegmentaria hacia distal y engrosamiento de cisura mayor. Se extiende hacia el hilio, con aumento de grosor de la pared posterior del lóbulo superior derecho y bronquio fuente ipsilateral, hasta la carina. Nódulos de naturaleza indeterminada de hasta 6mm : 4 en lóbulo superior, 4 en lóbulo medio y 2 en lóbulo inferior derechos; y 2 en lóbulo inferior izquierdo. Linfonodos aumentados de tamaño subcarinales de hasta 17 mm de diámetro mayor, paratraqueales derechos, paraesofágico superior derecho y paratraqueal superior izquierdo. Pequeño foco de neumotórax anterior a lòbulo medio. Lesiones líticas en los cuerpos vertebrales T10, T11 y L1, con aplastamiento de estos y signos de invasión del canal medular. Lesión lítica en la glenoides de la escápula izquierda y en costillas izquierdas. Corazón de tamaño normal.

Impresión diagnóstica:
Masa pulmonar de aspecto neoplásico en lóbulo superior derecho. Adenopatías mediastínicas ipsi y contra laterales a la lesión pulmonar. Lesiones osteoliticas costales y vertebrales, con extensión hacia el canal medular. Nódulos pulmonares de naturaleza indeterminada.